INFORME DE TC DE TÓRAX

HALLAZGOS:
Tráquea y bronquios principales permeables. No se observa focos de condensación pulmonar. Nódulo pulmonar sólido de 2 mm en el segmento basal posterior del lóbulo inferior izquierdo (imagen 182). Pleura y pericardio sin alteraciones. Corazón de tamaño normal. Grandes vasos mediastínicos de trayecto calibre normal. No se observa linfonodos mediastínicos ni hiliares aumentados de tamaño. No se identifica lesiones óseas traumáticas ni de aspecto agresivo. Nódulos tiroideos bilaterales, de hasta 5 mm.

IMPRESIÓN:
Pequeño nódulo pulmonar del lóbulo inferior izquierdo, de aspecto indeterminado. Pequeños nódulos tiroideos.